INFORME DE TC DE TÓRAX
HALLAZGOS: Examen técnicamente adecuado, con buena opacificación de la arteria pulmonar y sus ramas. Se aprecia defecto de llene en las arterias para el segmento posterior del LSD, arteria interlobar con extensión hacia el origen de la arteria para el lóbulo medio y la arteria para el segmento superior del LID. Destaca paso del medio de contraste hacia las arterias de los segmentos basales inferiores No se observan defectos de llene en el árbol arterial pulmonar izquierdo compatibles con trombos. Tronco de la arteria pulmonar de 23 mm de diámetro. Se observa moderado hemopericardio el cual impresiona generar compresión sobre las cavidades derechas, con aparente solución de continuidad en el borde antero-superior de la aurícula izquierda, con salida del medio de contraste hacia la cavidad pericarica, lo que se hace mas evidente en las fases tardias. Grandes vasos mediastínicos sin alteraciones. Como variante anatómica se aprecia el drenaje de la vena hemiacigos en el tronco venoso braquicefalico izquierdo. Vía venosa central subclavia derecha, con su extremo distal en la aurícula derecha. No se observan linfonodos mediastínicos aumentados de tamaño. Superficies pleurales y pericardio sin alteraciones. Árbol traqueo-bronquial principal permeable. Tubo endotraqueal con su extremo distal insinuado en el bronquio fuente derecho. Pulmones parcialmente insuflados. Quiste de 12 mm en la língula, inespecífico. Leve derrame pleural bilateal, asociado a pequeñas atelectasias pasivas adyacentes. Sonda enteral con extremo infradiafragmático. Hernia hiatal por deslizamiento con ascenso del fondo gástrico al tórax. Fracturas costales derechas de aspecto antiguo.
IMPRESIÓN: Signos de tromboembolismo pulmonar de la arteria para el segmento posterior del LSD y de la arteria interlobar. Hemopericardio que impresiona generar compresión sobre las cavidades derechas, y con salida activa del medio de contraste por aparente solucon de continuidad en el brode antero-superior de la aurícula izquierda. Intubación baja con tubo insinuado al bronquio fuente derecho. Leve derrame pleural bilateal, asociado a pequeñas atelectasias pasivas adyacentes. Hernia hiatal por deslizamiento con ascenso del fondo gástrico al tórax.